Tomografía computada de tórax

Hallazgos:
Se obtiene adecuado contraste de arteria pulmonar y sus ramas segmentarias. No se identifican defectos de llene en arteria pulmonar y sus ramas segmentarias, compatibles con TEP. Arteria pulmonar mide 18 mm de diámetro de sección y la relación ventrículo derecho, ventrículo izquierdo es menor a 1. Enfisema paraseptal en ambos vértices pulmonares. Pequeña imagen de condensación pulmonar basal izquierda concordante con fenómeno atelectásico pasivo. Bandas parenquimatosas densas, bibasales, con patrón de distribución perilobular, asociado a leve condensación periférica subpleural. No se observa derrame pleural

Impresión:
Examen negativo para tromboembolismo pulmonar actual. Enfisema pulmonar. Las opacidades basales visibles podrían ser manifestación de leve de neumonia organizada o sólo fenómenos residuales post-operatorios.